Tomografía computada de tórax

Descripción de hallazgos:
Se obtiene contraste adecuado de la arteria pulmonar y sus ramas. El tronco de la arteria pulmonar mide 2.1 cm de diámetro. No identifico defectos de llene sugerentes de trombo. Arbol traqueobronquial principal permeable. En ambos ápices pulmonares se observan algunas imágenes de aspecto secuelar. No se observan focos de condensación, derrame pleural ni neumotórax. Aorta de calibre normal. No se observan linfonodos mediastínicos aumentados de tamaño. Relacion VD/VI <1. leve aumento del diámetro del ventrículo izquierdo.

Impresión:
Examen negativo para tromboembolismo pulmonar.